Informe de TC de tórax
Hallazgos: Árbol traqueo bronquial principal permeable. Traqueostomía con extremo distal a 47 mm de la carina. Importante regresión de los focos de condensación bilaterales, persistiendo focos predominantemente de distribución de peribroncovascular. No se observa aparición de nuevos focos de condensación. Leve disminución del derrame pleural bilateral. Corazón de tamaño normal. Calcificaciones coronarias. Leve cantidad de líquido pericárdico. Grandes vasos del mediastino de calibre normal, permeables. Ateromatosis aórtica cálcica y de troncos supraaórticos. Catéter venoso central yugular izquierdo con extremo en vena cava superior. Sonda transesofágica con extremo distal infradiafragmático. Linfonodos mediastínicos de tamaño normal. Se retiró el catéter pig tail pleural derecho. Resto del examen sin cambios que consignar.
Impresión: Importante regresión de los focos de condensación bilaterales, sin evidencias de nuevos focos. Leve disminución del derrame pleural bilateral. Resto del examen sin cambios significativos.